Hallazgos:
Artefacto de movimiento respiratorio, que degrada la calidad del estudio. Vía aérea principal permeable. Tubo traqueal a 66 mm de la carina. No se observa focos de condensación ni nódulos pulmonares sospechosos. Pequeño nódulo de 2 mm en el segmento anterior de lóbulo superior derecho (imagen 60), inespecífico. No se observa derrame pleural. Atelectasias bibasales. Grandes vasos mediastínicos permeables y de calibre conservado. Corazón de tamaño normal. Linfonodos mediastínicos normales. No se observa adenopatías axilares ni hiliares. Sonda enteral avanzada a estómago. Catéter central derecho con extremo distal insinuado en vena cava superior. Aumento difuso de tamaño de la glándula tiroides, del parénquima heterogéneo. Esqueleto torácico sin lesiones infiltrativas.

Impresión:
Bocio difuso. Resto del examen sin hallazgos significativos.